TOMOGRAFÍA COMPUTADA DE TÓRAX
HALLAZGOS: Árbol traqueo-bronquial principal permeable. Pulmones adecuadamente insuflados, sin imágenes de condensación. No se observan nódulos mayores a 4 mm. Mínimo derrame pleural izquierdo. Corazón de tamaño normal, pericardio fino. Tenues placas de ateroma calcificadas coronarias Grandes vasos mediastínicos de trayecto y calibre normales. Placas de ateroma calcificadas aorticas No se observan linfonodos mediastínicos aumentados de tamaño. Adenopatía epi pericárdica derecha de 9 mm. Esqueleto torácico sin lesiones traumáticas ni infiltrativas evidentes.
IMPRESIÓN: Adenopatía epipericardica derecha. Ateromatosis aortocoronaria. Mínimo derrame pleural izquierdo.